Tomografía computada de tórax

Descripción de hallazgos:
La aorta ascendente mide 4 cm de diámetro mayor y la aorta descendente 3,4 cm. El anillo valvular mide 2,4 cm. Ateromatosis aórtica a nivel del cayado y la aorta descendente que compromete los troncos supraaórticos. Estos últimos no muestran áreas de estenosis. En región media de la aorta descendente se observa una pequeña saliente del perfil en el lumen, que no se asocia a hematoma adyacente. Las arterias bronquiales son prominentes y nacen en el origen de la aorta descendente hacia lateral. Arteria pulmonar de calibre normal, sin imágenes de trombos en su interior. Corazón de tamaño conservado. La pared del ventrículo izquierdo es prominente. Linfonodos mediastínicos menores de 10 mm. En el parénquima pulmonar destaca enfisema paraseptal y centrolobulillar sin predominio específico. Además, se observan extensas áreas de aumento de densidad en vidrio esmerilado que predominan en las regiones inferiores con algunas áreas de respeto que le dan aspecto en mosaico en los lóbulos inferiores, que sugieren una enfermedad pulmonar intersticial asociada al uso de tabaco. En el lóbulo superior derecho adyacente a la cisura menor se observa un nódulo de 6 mm y en el segmento superior del lóbulo inferior un nódulo periférico de 7 mm. En el segmento posterior del lóbulo inferior izquierdo se observa un nódulo de 5 mm.

Impresión:
Ateromatosis aórtica. Leve dilatación de aorta ascendente. Enfisema pulmonar. Las opacidades en vidrio esmerilado visible en el parénquima sugieren una enfermedad pulmonar intersticial asociado al tabaco (neumonia intersticial descamativa). Nódulos pulmonares de aspecto tomográfico indeterminado.